TC de tórax
Hallazgos: Árbol traqueo-bronquial principal permeable. Nódulos sólidos de contornos lobulados y levemente espiculados de hasta 17 mm, en el lóbulo medio y en la língula, este último con broncrograma. No se aprecian otros nódulos mayores de 6 mm. En mediastino se identifica la presencia de una imagen hipodensa heterogénea con algunas burbujas de gas en su espesor y marginada parcialmente por un borde que realza con el uso de contraste, es de ubicación subcarinal y con extensión hacia la región hiliar derecha, ambos bolsillos miden aproximadamente 34 x 24 mm y 32 x 27 mm respectivamente en sus ejes axiales mayores. En región subcarinal se sitúa entre ambos bronquios fuentes, contactando por anterior la rama derecha de la arteria pulmonar y por posterior el esófago. Transcurren a través de esta colección algunos vasos arteriales bronquiales que nacen del arco de la aorta y de ramas segmentarias para lóbulo inferior derecho. Se asocia a aumento de atenuación del tejido adiposo mediastínico adyacente y del que rodea la tráquea distal, así como también la presencia de algunas adenopatías, con una de mayor tamaño en el espacio paratraqueal inferior derecho de 10 mm, de aspecto reactivo. Engrosamiento de los septos de predominio en bases pulmonares y subpleural, algo mayor en el lóbulo inferiores derecho. Leve enfisema paraseptal. No se observa derrame pleural. Pericardio fino. Corazón de tamaño normal. Grandes vasos mediastínicos de calibre conservado. Como variante anatómica se observa emergencia de la arteria vertebral izquierda desde el arco de la aorta. Ateromatosis parcialmente calcificada de la aorta torácica y de los vasos supraaórticos. No se observa lesiones óseas destructivas evidentes.
Impresión diagnóstica: Colección mediastínica en situación subcarinal e hiliar derecha, que dado antecedentes puede corresponder abscedación de masa- conglomerado adenopatías o secundario procedimiento reciente. Nódulos pulmonares bilaterales de aspecto neoplásico. Engrosamiento septal, posiblemente en contexto de congestión linfática o linfangitis carcinomatosa. Leve enfisema pulmonar. Ateromatosis aórtica y de vasos supraaórticos.